Descripción de hallazgos: Arbol traqueobronquial principal permeable. Corazón aumentado de tamaño. No se identifica derrame pericárdico. Aorta y ramas supraaórticas principales permeables. La aorta ascendente mide 48 mm de diámetro mayor. La aorta descendente mide 30 mm. de diámetro. El tronco de la arteria pulmonar medido a nivel de la bifurcación, mide 42 mm. Linfonodos mediastínicos e hiliares normales En el parénquima pulmonar no se identifican focos de condensación. Finas atelectasias lineales subsegmentarias bibasales. Nódulos pulmonares bilaterales de 4 mm o menos. No identifico derrame pleural ni neumotórax. El examen con ventana ósea no evidencia hallazgos relevantes que consignar.
Impresión diagnóstica: Pequeños nódulos pulmonares bilaterales de naturaleza indeterminada. Aneurisma de la aorta ascendente. Cardiomegalia. Dilatación del tronco de la arteria pulmonar, sugerente de hipertensión pulmonar.